Tomografía computada de tórax
Hallazgos: Adecuada opacificación de la arteria pulmonar y sus ramas principales, no identificando defectos de llene categóricos sugerentes de tromboembolismo pulmonar. Menor opacificación de algunas ramas subsegmentarias de los segmentos medial del LM y anterior del LID, que impresionan por artefacto de flujo. Corazón de tamaño conservado, con adecuada relación de las cámaras ventriculares. Tronco de la arteria pulmonar de 29 mm. Tubo traqueal a 49 mm de la carina. Árbol traqueo-bronquial principal permeable. Disminución del volumen pulmonar. Comparativamente con estudio previo las opacidades pulmonares basales se han resuelto parcialmente, siendo más evidente en los lóbulos inferiores donde han disminuido las condensaciones peribronquiales, persistiendo algunos imágenes de condensación y bandas parenquimatosas más bien hacia la periferia de ambas bases pulmonares. En lóbulos superiores se observa aumento de densidad de las opacidades pulmonares periféricas, observando actualmente algunos focos de condensación donde antes predominaba el vidrio esmerilado. Se han agregado imágenes de condensación o atelectasia de los segmentos anteriores de los lóbulos superiores, del lóbulo medio y língula. No ha aparecido derrame pleural ni alteración evidente de la arquitectura bronquial. Pericardio sin alteraciones. Sonda enteral con extremo distal en fondo gástrico.
Impresión diagnóstica: El estudio sin evidencia de tromboembolismo pulmonar. Control de neumonía covid 19 conocida, sin elementos categóricos de organización. Si bien se aprecia cierta progresión del compromiso pulmonar en lóbulos superiores, existe disminución en lóbulos inferiores. Aumento de las imágenes de condensación o atelectasia hacia el aspecto anterior de ambos campos pulmonares, aunque estos pueden estar determinados por la posición en prono. Resto sin cambios.